TOMOGRAFÍA COMPUTADA DE TÓRAX
HALLAZGOS: Vía aérea principal permeable. No se identifica nódulos pulmonares mayores de 5 mm. Algunas bandas atelectásicas subsegmentarias bibasales. Mínimo enfisema pulmonar paraseptal. Ya no se observa derrame pleural. Grandes vasos mediastínicos de calibre y trayecto conservado, con algunas placas parcialmente calcificadas parietales aórticas y otras hipodensas de superficie irregular en la aorta descendente. Corazón de tamaño normal. Linfonodos mediastínicos de tamaño normal. Reservorio de quimioterapia subcutáneo ubicado en el tercio superior del hemitórax derecho con catéter central derecho con extremo distal en aurícula derecha. Esqueleto torácico sin lesiones traumáticas ni infiltrativas. Pequeña hernia hiatal por deslizamiento.
IMPRESIÓN: Examen sin evidencia de diseminación secundaria en el tórax. Ateromatosis aórtica. Pequeña hernia hiatal.